TOMOGRAFÍA COMPUTADA DE TÓRAX
DESCRIPCIÓN DE HALLAZGOS: Tráquea y bronquios principales permeables. Lóbulos inferiores disminuidos de volumen. Compromiso pulmonar homogéneo caracterizado por vidrio esmerilado y retículo bilateral, mayor en los lóbulos inferiores, la distribución es periférica en las regiones medias y superiores y difuso en los lóbulos i No se observa focos de condensación ni nódulos de carácter sospechoso. Tronco arterial pulmonar mide 32 mm. Placas ateromatosas calcificadas en troncos supraaórticos, aorta y arterias coronarias. No se observa derrame pleural. No se visualiza adenopatías mediastínicas ni hiliares. Corazón de tamaño normal. No se observa derrame pericárdico. Esqueleto torácico sin lesiones destructivas.
IMPRESIÓN: Enfermedad pulmonar difusa con patrón NSIP fibrosa. Dilatación de la arteria pulmonar. Ateromatosis cálcica aorto-coronaria y de troncos supraaórticos.